Informe de TC de tórax

Hallazgos:
Árbol tráqueo-bronquial principal permeable. Nódulos sólidos de 4 y 2 mm en el segmento anterior del lóbulo superior derecho y de 6 mm en el lóbulo medio. Atelectasia subsegmentaria de la base izquierda. Leve enfisema paraseptal. No se observa derrame pleural. Grandes vasos mediastínicos de trayecto y calibre normal. Calcificaciones parietales del arco aórtico. Algunos linfonodos de hasta 9mm a nivel pretraqueal derecho y paraaorticos y aorto pulmonares de hasta 8 mm (medidos en el eje corto). Corazón de tamaño normal.

Impresión diagnóstica:
Nódulos pulmonares derechos de naturaleza indeterminada. Atelectasia subsegmentaria de la base izquierda. Ateromatosis cálcica del arco aórtico.